TC de tórax
Hallazgos: Árbol traqueobronquial principal permeable. No se observan focos de condensación. Opacidad alargada paracisural derecha de 9 mm. Algunos nódulos pulmonares bilaterales, el mayor de 4 mm en el segmento superior del lóbulo inferior izquierdo. Imagen nodular de 13 mm basal izquierda adyacente al plano diafragmático, que puede corresponder a lesión real o a artefacto por volumen parcial. No se observa derrame pleural. Dilatación de la aorta ascendente hasta 40 mm de diámetro. El resto de los vasos mediastínicos son de calibre normal. Ateromatosis calcificada de aorta, coronarias y troncos supraaórticos. Cámaras cardíacas de tamaño normal. No se observa derrame pericárdico. No se identifican linfonodos mediastínicos aumentados de tamaño. Algunos se encuentran calcificados. Lesiones focales hipodensas en el hígado, posiblemente quísticas. Vesícula biliar en porcelana.
Impresión: Pequeños nódulos pulmonares bilaterales y opacidad paracisural derecha de aspecto indeterminado. Extensa ateromatosis aorto-coronaria y de troncos supraaórticos. Ectasia de aorta ascendente.